Tomografía computada de tórax
Descripción de hallazgos: Tráquea y árbol bronquial principal permeable. Bronquiectasias cilíndricas, mayores en ambos lóbulos inferiores y en el lóbulo medio. Tenues opacidades subpleurales bilaterales de aspecto hipoinsuflatorio. No se observan focos de condensación. Pequeño opacidad nodular mixta de 5 mm en el segmento superior del LID (imagen 133). Ascenso diafragmático derecho y bandas atelectásica subsegmentarias en ambas bases. Corazón de tamaño normal. No se observa derrame pericárdico. Grandes vasos mediastínicos de tamaño y calibre conservados. El tronco de la arteria pulmonar mide 23 mm. Ateromatosis del arco aórtico, vasos supraaórticos y aorta descendente. Linfonodos calcificados paratraqueal inferior izquierdo, subcarinal e hiliar izquierdo. Adenopatías en la cadena mamaria interna derecha, de hasta 9 mm en su eje menor. Bocio difuso. Lesión ósea con componente mixto esclerótico y lítico en el cuerpo vertebral de T12. Incurvación escoliótica y espondilosis dorsal. Mastectomía derecha. Engrosamiento cutáneo y lesión nodular alargada 9mm x 3,6 mm, en el plano celular subcutáneo de la región mamaria derecha, sin plano de clivaje evidente el tejido muscular subyacente.
Impresión: Engrosamiento cutáneo y lesión nodular subcutánea de la región mamaria derecha, de naturaleza indeterminada. Asocia adenopatías en cadena mamaria interna derecha. Hallazgos a evaluar en forma dirigida. Lesión ósea de aspecto sospechoso en cuerpo vertebral de T12. Considerar complementar estudio con RM. Nódulo mixto derecho, de naturaleza indeterminada. Se sugiere controlar. Bronquiectasias bilaterales. Ateromatosis aórtica y de vasos supraaórticos.